Informe de TC de tórax
Descripción de hallazgos: Arbol tráqueo bronquial principal permeable. Derrame pleural derecho de severa cuantía, con densidad de líquido, sin signos de loculación ni realce pleural, asociado a atelectasia del lóbulo inferior derecho y atelectasia parcial del lóbulo medio. Engrosamiento del intersticio septal y peribroncovascular pulmonar derecho, mayor en lóbulo superior. Derrame pleural izquierdo leve. No se observa focos de condensación ni nódulos mayores a 4 mm. Derrame pericárdico de gran cuantía, con un bolsillo de 25 mm. Grandes vasos mediastínicos de trayecto y calibre conservado. Presencia de linfonodo en la cadera cervical baja, de 11 mm. No se observan otros linfonodos mayores a 10 mm. Compromiso osteoblástico difuso, especialmente en cuerpos vertebrales.
Impresión: Derrame pleural derecho severo asociado a atelectasia lobar inferior y parcial del lóbulo medio. Derrame pericárdico severo y derrame pleural izquierdo leve. Compromiso osteoblástico difuso con aspecto de implantes secundarios. Adenopatía cervical inferior derecha.